Tomografía computada de tórax

Descripción de hallazgos:
Aorta torácica permeable, sin imágenes parietales espontáneamente hiperdensas ni flap de disección. Origen de los troncos supraaórticos, tronco celíaco, arterias renales y arteria mesentérica superior permeables. Las medidas de la raíz de la aorta son (en mm): Plano valvular: 24 mm Región sinusal: 36 mm Unión sinotubular: 34 mm Aorta ascendente: 49 mm Tronco de la arteria pulmonar de calibre normal. Corazón de tamaño conservado. Linfonodos mediastínicos de tamaño normal. Vía aérea principal permeable. No se observa imágenes de condensación. No se observa derrame pleural. Pequeña imagen quística de contenido aéreo de 9 mm en el lóbulo inferior derecho. Aumento de tamaño de la glándula tiroides, con algunas imágenes nodulares hipoedensas.

Impresión:
Dilatación de aorta ascendente. Bocio nodular.